Informe de TC de tórax

Hallazgos:
Árbol tráqueo-bronquial principal permeable. Grandes vasos mediastínicos de trayecto y calibre normales. Disminución de volumen de ambos lóbulos inferiores asociado a bronquiectasias por tracción, sin cambios respecto a examen previo. No se observa derrame pleural. No se observa linfonodos mediastínicos aumentados de tamaño. Corazón de tamaño normal. Persiste imagen de trombosis en la vena yugular derecha Masa cervical posterior izquierda con compromiso de arco costal C1

Impresión:
Atelectasias bibasales asociado a bronquiectasias. Trombosis de vena yugular derecha. Masa cervical posterior izquierda.